Tomografía computada de tórax
Hallazgos: Tráquea y bronquios principales permeables. Pulmones de volumen normal, presenta finas opacidades lineales centrolobulillares de predomino en lóbulos superiores. No se observa evidencia de fibrosis pulmonar. Leve engrosamiento difuso de las paredes bronquiales. Calcificación moderada del arco aórtico y aorta descendente, calcificación coronaria moderada. Pericardio fino y sin derrame. Superficies pleurales libres, sin derrame pleural. Corazón y vasos mediastínicos de calibre y trayecto normal, linfonodos menores de 10 mm en ubicación paratraqueal e hilio izquierdo. Las imágenes de abdomen superior muestran una hernia de contenido adiposo de la línea media supraumbilical. Tiroides aumentada de tamaño, aspecto heterogéneo.
Impresión: Signos de bronquiolitis respiratoria. Ateromatosis aórtica y coronaria. Bocio